Descripción de hallazgos:
Examen limitado por artefacto por movimiento respiratorio y adquisición en espiración. Árbol traqueo - bronquial principal permeable. Pequeño traqueocele de 10 mm posterolateral derecho. Pequeño nódulo de 3 mm en el segmento apical del LSD (imagen 53, serie 2), nódulo de 5 mm en el segmento apical del lóbulo superior derecho (imagen 74), nódulo subpleural de 5 mm en el segmento basal posterior del LID (imagen 172) y nódulo de 4 mm en el segmento lateral del lóbulo medio (imagen 112). Tenues opacidades periféricas en vidrio esmerilado en el lóbulo medio y en el lóbulo inferior izquierdo. Superficies pleurales y pericardio sin alteraciones. Aumento de tamaño de la aurícula izquierda. Calcificaciones en arterias coronarias. Grandes vasos mediastínicos de trayecto y calibre normales. Calcificaciones parietales de la aorta descendente y porción proximal de carótida primitiva izquierda. No se observa linfonodos mediastínicos aumentados de tamaño. Esqueleto torácico sin lesiones traumáticas e infiltrativas evidentes. Irregularidad del cuarto arco costal anterior izquierdo, inespecífica. Pequeños nódulos hipodensos tiroideos bilaterales. Pequeña hernia hiatal por deslizamiento.

Impresión:
Pequeños nódulos pulmonares derechos de naturaleza indeterminada. Tenues focos de vidrio esmerilado en lóbulo medio y lóbulo inferior izquierdo que pueden ser de origen inflamatorio. Ateromatosis aortocoronaria. Pequeña hernia hiatal.